TOMOGRAFÍA COMPUTADA DE TÓRAX
HALLAZGOS: Sonda de alimentación con extremo distal en bronquio del segmento superior del LID. Se logra adecuado contraste a nivel de arteria pulmonar y ramas segmentarias. No se observan defectos de llene sugerentes de trombos. Arteria pulmonar a nivel de la bifurcación de calibre normal, mide 23 mm. Restantes vasos mediastínicos de trayecto y calibre normal. La aorta ascendente mide 25 mm y la descendente 26 mm. Cámaras cardiacas de tamaño normal, sin desviación de septo y con relación VD/VI menor a 1. Áreas parcheadas de vidrio esmerilado en el lóbulo superior derecho. Focos de condensación en lóbulo inferior derecho y segmentos basales del LII. No se observa derrame pleural. No se observa linfonodos mediastínicos aumentados de tamaño.
IMPRESIÓN DIAGNÓSTICA: Examen negativo para tromboembolismo pulmonar. Focos de condensación en ambos lóbulos inferiores.